TOMOGRAFÍA COMPUTADA DE TÓRAX
HALLAZGOS: Árbol tráqueo-bronquial principal permeable. Grandes vasos mediastínicos de trayecto y calibre normal. Pulmones bien insuflados, sin imágenes de condensación. Áreas aisladas de enfisema centroacinar bilateral. Dos nódulos sólidos de 2 y 4 mm en segmento lateral del lóbulo medio, este ultimo poligonal, posiblemente linfonodo intrapulmonar. Nódulo calcificado de 3 mm, benigno en segmento posterior de lóbulo superior derecho. No se observa derrame pleural. No se observa linfonodos mediastínicos aumentados de tamaño. Corazón de tamaño normal.
IMPRESIÓN: Nódulos pulmonares de lóbulo medio de naturaleza indeterminada. Por tratarse de nòdulos menores de 4 mm, las guias de manejo recomiendan control en plazo de 12 meses en pacientes con factores de riesgo.